Tomografía computada de tórax

Hallazgos:
Lobectomía superior derecha. Tráquea permeable. Bronquiectasias y atelectasia cicatricial del lóbulo inferior derecho. Imagen quística alargada en el lóbulo medio y opacidad nodular en el mismo lóbulo de aproximadamente 13 mm, sin variaciones. Bandas parenquimatosas densas de aspecto cicatricial en el lóbulo inferior izquierdo. Algunos nódulos pulmonares derechos, el de mayor tamaño en el lóbulo inferior de 6 mm, que ha aumentado discretamente respecto a estudio previo (medía 5 mm). Cambios post pleurodesis derechos con leve derrame residual en el seno costofrénico posterior. Grandes vasos mediastínicos de calibre conservado. Corazón de tamaño normal. Linfonodos mediastínicos de tamaño normal. Pequeña hernia hiatal por deslizamiento. Catéter reservorio en pared torácica anterior izquierda con catéter con extremo en vena cava superior.

Impresión diagnóstica:
Control de neoplasia pulmonar, con discreto aumento de tamaño de los nódulos pulmonares derechos.